Tomografía computada de tórax

Descripción de hallazgos:
Árbol traqueo-bronquial principal permeable. Parénquima pulmonar sin imágenes de condensación. Pequeños nódulos centrolobulillares y opacidades nodulares, algunos de ellos en vidrio esmerilado, bilaterales, de predominio en el LSI No se observan nódulos de aspecto sospechoso. Corazón de tamaño normal. No se observa derrame pericárdico. Grandes vasos mediastínicos de trayecto y calibre normales. Ateromatosis calcificada de la aorta torácica y sus ramas coronarias y tronco supraaórticos. No se observan linfonodos mediastínicos aumentados de tamaño. No se observa derrame pleural. Esqueleto torácico sin lesiones óseas destructivas.

Impresión:
Nódulos pulmonares centrolobulillares bilaterales de naturaleza indeterminado. Pudieran estar en contexto de una bronquiolitis respiratoria. No se observan nódulos de aspecto sospechoso. Ateromatosis aortocoronaria y de los troncos supraaortico.